Descripción de hallazgos: Árbol tráqueo-bronquial principal permeable. Derrame pleural bilateral, levemente mayor que en examen previo, no se observa engrosamiento pleural evidente. No se observan focos de condensación, no se observa aumento de atenuación en vidrio esmerilado descritas de examen previo, disminución del engrosamiento bronquial de predominio en lóbulos inferiores en comparación a examen previo. No se observan nódulos mayores a 4 mm. Atelectasias basales bilaterales en relación al derrame pleural y bandas atelectásicas subsegmentarias bilaterales. Grandes vasos del mediastino de trayecto normal. Aumento del calibre del tronco de la arteria pulmonar, mide 30 mm. Ateroesclerosis aórtica. Silueta cardíaca de tamaño normal. No se observan linfonodos hiliares o mediastínicos aumentados de tamaño. Linfonodos mediastínicos calcificados. Leve derrame pericárdico, levemente mayor que en examen previo. Aplastamiento de cuerpos vertebrales dorsales T6 y T9 y proceso destructivo T10 y T11.
Impresión: Derrame pleural bilateral levemente mayor que en examen previo. Leve derrame pericárdico. Aumento del calibre del tronco de la arteria pulmonar. Atelectasias bibasales y bandas atelectásicas subsegmentarias. Lesiones óseas compatibles con antecedentes de tuberculosis.